HALLAZGOS:
Traquea y bronquios permeables. En ambos pulmones se observan pequeños nódulos menores de 3 mm., no calcificados. No se observan focos de condensación ni signo de enfermedad intersticial. Grandes vasos de configuración y calibre conservado. Corazón de tamaño normal. Calcificaciones parietales aórticas. No se observa linfonodos hiliares o mediastínicos aumentados de tamaño. Hernia hiatal con contenido adiposo en su interior.

IMPRESIÓN:
Pequeños nódulos pulmonares bilaterales de aspecto tomográfico indeterminado. Se sugiere controlar. Hernia hiatal. Ateromatosis aórtica.